TC de tórax
Antecedentes clínicos: Placa pleural derecha calcificada.
Descripción de hallazgos: Tráquea y bronquios de calibre normal, permeables. Placas pleurales derechas, algunas calcificadas en pared torácica y reborde pleural diafragmático de hasta 3mm de espesor. No se identifican áreas de condensación. Granulomas pulmonares calcificados en el lóbulo inferior derecho de hasta 5 mm. No hay evidencias de derrame pleural. Corazón de tamaño normal. Calcificaciones en el anillo valvular mitral y plano valvular aórtico. Arteria pulmonar de calibre normal. Aorta de de calibre normal, levemente elongada, con placas de ateroma calcificada las paredes. Extensas calcificaciones en arterias coronarias Ateromatosis cálcica en el tronco vasculares supraaórticos. Linfonodos calcificados en hilio pulmonar derecho, residuales. No se identifican otras adenopatías. No se observan lesiones óseas destructivas. Cambios degenerativos de la columna dorsal.
Impresión: Placas pleurales calcificadas derechas, de aspecto antiguo, secuelar. Ateromatosis aortocoronaria. Valvulopatía aórtica.